TC de tórax

Hallazgos:
Vía aérea principal permeable. Persiste nódulo pulmonar espiculado en segmento anterior LSI de 19 x 23 mm, sin cambios significativos. La masa del segmento anterior de LSD actualmente mide 46 x 17 mm (medía 47 x 13). Atelectasias subsegmentarias adyacentes a estas lesiones. Nódulo sólido espiculado (img 68) en LM, que ha aumentado su tamaño levemente, actualmente mide 8 mm (medía 5 mm). Superficies pleurales y pericárdicas sin alteraciones. Corazón de tamaño normal. Grandes vasos mediastínicos de trayecto y calibre normal. El tronco de la arteria pulmonar mide 24 mm. y la aorta ascendente mide 28 mm. No se observan linfonodos mayores a 10 mm de diámetro menor. Alteraciones escleróticas de cuerpos vertebrales sin cambios. Nódulos tiroideos a derecha, sin cambios respecto a examen previo.

Impresión:
Masa y nódulos pulmonares conocidos, en el lóbulo superior derecho de leve mayor tamaño. Nódulo en LM, también de mayor tamaño.